Informe de TC de tórax
Hallazgos: Tráquea y bronquios principales permeables. Fenómenos atelectásicos en ambas bases pulmonares. No observo signos de enfermedad pulmonar intersticial, nódulos ni masas pulmonares. Prótesis valvular aórtica, dilatación de la aorta ascendente, la cual alcanza 5.2 cm. Calcificación del arco y segmento descendente. Arteria pulmonar de calibre normal. No hay adenopatías mediastínicas. Cerclaje de alambre esternal continuo. No observo alteraciones pericárdicas. Se observa un par de lesiones hipodensas en los cortes abdominales altos a nivel del hígado sugerente de quistes.
Impresión diagnóstica: Examen sin evidencias de enfermedad pulmonar intersticial. Prótesis valvular aórtica, dilatación de la aorta ascendente. Atelectasias bibasales subsegmentarias.